Descripción de hallazgos: Árbol tráqueo-bronquial principal permeable con tubo traqueal cuyo extremo distal se ubican en el bronquio fuente derecho. Grandes vasos mediastínicos de trayecto y calibre normal. Condensación basal posterior derecha y en menor medida izquierda. No se observa derrame pleural ni neumotórax. No se observa linfonodos mediastínicos aumentados de tamaño. Corazón de tamaño normal.
Impresión diagnóstica: Monointubación bronquial derecha. Condensaciones basales, mayor a derecha.